Informe de TC de tórax

Descripción de hallazgos:
Traquea en vaina de sable. Dilatación bronquial focal superior izquierdo. Engrosamiento bronquial bilateral de predominio basal asociado a dilatación bronquial y nódulos centrolobulillares. No se observa foco de condensación ni derrame pleural. Se identifican tres nódulos pulmonares en lóbulo inferior izquierdo, el mayor en segmento basal posterior de 2.6 mm. Importante enfisema paraseptal de predominio en lóbulos superiores. Opacidades lineales y reticulares de distribución periférica, asociado a bronquiolectasias por tracción y panalización. Tamaño cardíaco normal. Grandes vasos mediastínicos de calibre normal y trayecto conservado. Aorta ascendente mide 36 mm, descendente 27 mm y tronco de la arteria pulmonar 27 mm. Ateromatosis aórtica con algunas placas marginales en cayado de la aorta. Se identifica linfonodo mediastínico paratraqueal inferior derecho aumentado de tamaño hasta 11 mm. Parénquima tiroideo sin alteraciones. Esqueleto óseo sin lesion destructivas. Se observa enfisema de partes blandas en región dorsal posterior. Leve neumoperitoneo Adelgazamiento parenquimatoso de riñón derecho de 20 mm de longitud.

Impresión:
Enfisema asociado a fibrosis de predominio basal bilateral. Bronquiectasias leves y opacidades centrolobulillares que corresponden a impactación mucosa o bronquiolitis infecciosa. Ateromatosis aórtica. Leve neumoperitoneo